HALLAZGOS: La lesión pulmonar principal ubicada en el segmento apical del lóbulo superior derecho en el estudio previo medía 2,2 cm y en el actual mide 2,0 cm. Nódulo de base pleural a nivel del lóbulo medio, que en el estudio previo medía 7 mm y en el estudio actual mide 7 mm. Hay dos nódulos de 2 mm cada uno subpleurales ubicados en la periferia del segmento posterior del lóbulo superior derecho, que no eran evidentes en estudio previo lo que puede obedecer a factores técnicos (menor insuflación pulmonar). La masa de adenopatías mediastínicas confluentes ubicada en la región paratraqueal superior e inferior derechas en el estudio previo medía 4,8 cm y en el estudio actual mide 3,8 cm. Aorta torácica con ateromatosis parietal, bien presente en arterias coronarias. Arteria pulmonar de calibre normal, permeables. Corazón de tamaño normal. Ha disminuido significativamente el derrame pericárdico, correspondiendo actualmente a una fina lámina de líquido. En los segmentos que incluyen abdomen cabe consignar la persistencia de una lesión sólido-quística de la cola del páncreas.
IMPRESIÓN DIAGNÓSTICA: Control de neoplasia pulmonar y conglomerado de adenopatías mediastínicas, en que se muestra disminución significativa de tamaño de dicho conglomerado de adenopatías y leve disminución de tamaño de la lesión primaria pulmonar. Dos pequeños nódulos que no eran evidentes en estudio previo posiblemente por hipoinsuflación pulmonar a nivel del lóbulo superior derecho. Nódulo pulmonar del lóbulo medio, estable.